Hallazgos:
Árbol tráqueo-bronquial principal permeable. Grandes vasos mediastínicos de trayecto y calibre normal. Escasas placas calcificadas en las paredes aórticas. Pulmones bien insuflados, sin sombras de condensación. Nódulo de 2 mm en el segmento apical del lobulo superior derecho. Nódulo subpleural de 7 mm en el tercio medio y cara posterior del hemitórax derecho. No se observa linfonodos mediastínicos aumentados de tamaño. Corazón de tamaño normal.

Impresión:
Pequeño nódulo pulmonar y nódulo subpleural derecho de naturaleza indeterminada. Ateromatosis calcica aortica.